Tomografía computada de tórax
Antecedentes clínicos: Síndrome vena cava superior. Obs tromboembolismo pulmonar. Se disponer de tomografía del 22 de septiembre para comparar.
Descripción de hallazgos: Se ha resuelto parcialmente el trombo para el segmento basal lateral y posterior del lóbulo inferior derecho. No se han agregado otras imágenes de trombos en la circulación pulmonar. Falta representación y disminución significativa del calibre de las arterias para el lóbulo medio, sin cambios. Tronco de la arteria pulmonar de calibre conservado, mide 29 mm. Corazón de tamaño normal. La relación VD - VI es menor de 1. Aorta torácica de trayecto y calibre conservado. Placas de ateroma principalmente en el cayado y aorta descendente, algunas gruesas de contorno irregular. Signos de trombosis de la vena yugular interna derecha con flujo periférico. Trombosis en el tronco venoso braquiocefálico derecho y de la vena cava superior en su trayecto, con disminución significativa del lumen en la región distal. Circulación colateral por la pared torácica y el mediastino. No se observan adenopatías hiliares o mediastínicas. Linfonodos cervicales inferiores y axilares normales. Tráquea y bronquios permeables. No se observan focos de condensación o nódulos sospechosos. Banda atelectásicas basales posteriores bilaterales. Pequeñas opacidades nodulares peribronquiales en el lóbulo medio, aspecto inflamatorio.
Impresión: Disminución de los trombos del lóbulo inferior derecho. Signos de trombosis venosa crónica con estenosis en arterias para el lóbulo medio. Trombosis de vena cava superior, tronco venoso braquiocefálico derecho en vena yugular interna derecha.